Tomografía computada de tórax
Hallazgos: Árbol traqueo-bronquial principal permeable. Opacidades en banda de aspecto atelectásico en ambos lóbulos inferiores. No se observan focos de condensación, tampoco signos de contusión pulmonar. No se observa neumotórax ni derrame pleural. Corazón aumentado de tamaño, Grandes vasos mediastínicos de trayecto y calibre normales. Leve ateromatosis cálcica aórtica. Tronco pulmonar de calibre normal. Linfonodo paratraqueal derecho calcificado de 11 mm. No se observan otros linfonodos mayores a 10 mm. Fracturas costales izquierdas no desplazadas desde el quinto al séptimo arco costal.
Impresión diagnóstica: Fracturas costales izquierdas no desplazadas, desde el quinto al séptimo arco costal anterior.